Tomografía computada de tórax
Descripción de hallazgos: Examen técnicamente adecuado, con buena opacificación de la arteria pulmonar y sus ramas. No se observan defectos de llene en el árbol arterial pulmonar compatibles con trombos. Tronco de la arteria pulmonar de 36 mm de diámetro. Aumento de tamaño de las cámaras cardiacas, con relación VD/VI < 1. Calcificaciones coronarias y en la válvula aórtica. Aorta de calibre conservado con múltiples placas ateromatosas calcificadas en su segmento ascendente, arco y segmento descendente. No se observan linfonodos mediastínicos aumentados de tamaño. Superficies pleurales y pericardio sin alteraciones. Árbol traqueo-bronquial principal permeable. No se observan imágenes de condensación ni nódulos sospechosos. Esqueleto torácico sin lesiones traumáticas ni infiltrativas evidentes. Dilatación de la vía biliar, sin factor obstructivo evidente en este estudio. Nódulo hipodenso de 10 mm en la suprarrenal izquierda, compatible con adenoma.
Impresión: Examen sin evidencias de tromboembolismo pulmonar. Dilatación del tronco de la arteria pulmonar. Cardiomegalia. Calcificaciones aorto-coronarias y de la válvula aórtica. Dilatación de la vía biliar sin factor obstructivo evidente en este estudio. Adenoma suprarrenal izquierdo.